INFORME DE TC DE TÓRAX

HALLAZGOS:
Árbol traqueobronquial principal permeable. Pulmones sin imágenes de condensación ni nódulos sospechosos. Atelectasia basal derecha secundaria a derrame pleural moderado. Mínimo enfisema pulmonar paraseptal. No se observa neumotórax. Superficies pleurales y pericardio sin alteraciones. Corazón de tamaño normal. Mínimo derrame pericárdico. Grandes vasos mediastínicos de calibre y trayecto normales. Placas parietales calcificadas en aorta y arterias coronarias. No se observa linfonodos aumentados de tamaño a nivel del mediastino. Esqueleto torácico sin lesiones traumáticas ni infiltrativas. Espondilosis y osteocrondrosis dorsal. INTERPRETACIÓN TOMOGRÁFICA: Derrame pleural derecho moderado asociado a atelectasia basal ipsilateral. Ateromatosis aórtica y coronaria. Mínimo enfisema pulmonar.